Tomografía computada de tórax

Hallazgos:
Examen con buena opacificación de la arteria pulmonar y sus ramas. Artefacto de movimiento respiratorio y adquisición en espiración. No se observan defectos de llene en el árbol arterial pulmonar compatibles con trombos. Tronco de la arteria pulmonar de 31 mm de diámetro. Cámaras cardiacas de tamaño conservado, con relación VD/VI < 1. Mínima cantidad de líquido pericárdico. Ateromatosis aórtica. No se observan linfonodos mediastínicos aumentados de tamaño. Superficies pleurales sin alteraciones. Tráquea y bronquios fuentes permeables. Contenido mucoso en bronquio derecho, no obstructivo. Opacidades en vidrio esmerilado periféricas posteriores simétricas en los lóbulos superiores, de aspecto hipoventilatorio. Otras opacidades en vidrio esmerilado peribroncovasculares en los segmentos basales de los lóbulos inferiores, sin bronquiectasias por tracción ni panal. Pequeña condensación nodular periférica en la língula. Esqueleto torácico sin lesiones. Cambios degenerativos de columna vertebral y glenohumerales. Nódulos hipodensos tiroideos. Hernia hiatal por deslizamiento.

Impresión:
Examen sin evidencias de tromboembolismo pulmonar. Vidrio esmerilado en lóbulos inferiores, inespecífico. Pequeña condensación lingular. Ateromatosis aórtica. Hernia hiatal. Nódulos tiroideos.